Informe de TC de tórax

Descripción de hallazgos:
Al comparar con estudio previo ha aumentado el derrame pleural izquierdo, el cual presenta francos signos de loculación en especial en la región postero-superior donde presenta también pequeñas burbujas aéreas en su espesor. Se ha agregado condensación y atelectasia del lóbulo inferior izquierdo. Leve neumotórax izquierdo libre visible en la región anterior. En la língula persiste condensación y la imagen de colección intraparenquimatosa. Actualmente también se observa derrame pericárdico que era muy discreto en el estudio previo. Condensación basal posterior derecha de aspecto atelectásico. No se observan linfonodos mediastínicos aumentados de tamaño. El tubo de drenaje se encuentra ubicado por fuera de la pared costal. Enfisema subcutáneo izquierdo.